Informe de TC de tórax

Descripción de hallazgos:
Tubo endotraqueal con su extremo distal insinuado en bronquio fuente derecho. Se han agregado atelectasias segmentarias basales izquierdas, persistiendo sin cambios las atelectasias subsegmentarias basales derechas. Se asocia a leve derrame pleural bilateral, que ya era visible en estudio previo, actualmente de mayor cuantía. Se ha hecho evidente un foco de condensación de la língula, con halo en vidrio esmerilado, de 14 mm de diámetro. También han aparecido múltiples opacidades nodulares, algunas de ellas en vidrio esmerilado, de distribución peribroncovascular de los segmentos posterior del lóbulo superior derecho y basal lateral del lóbulo inferior derecho. Algunas de estas opacidades nodulares confluyen formando focos de condensación de mayor tamaño. No se observa neumotórax. Corazón de tamaño normal. No se observa derrame pericárdico. Grandes vasos mediastínicos de trayecto y calibre normal. No se observan linfonodos aumentados de tamaño. Esqueleto tóracico sin lesiones traumáticas ni destructivas. Vía venosa central izquierda con extremo en vena braquiocefálica izquierda. Sonda de alimentación avanzada a estómago.

Impresión:
Focos de condensación bilaterales, de probable origen infeccioso. Atelectasias bibasales. Leve aumento del derrame pleural bilateral.